Informe de TC de tórax

Hallazgos:
Vía aérea principal permeable. Engrosamiento bronquial difuso. Pulmones adecuadamente insuflados, sin imágenes de condensación. Nódulo cavitado de 10 mm rodeado por halo en vidrio esmerilado en segmento anterior del lóbulo superior derecho. No se observan otros nódulos sospechosos. Bandas atelectásicas en ambas bases pulmonares. Superficies pleurales y pericardio sin alteraciones. Grandes vasos mediastínicos de calibre conservado. Corazón de tamaño normal. No se observan linfonodos mediastínicos aumentados de tamaño. Fractura no desplazada del quinto arco costal anterior derecho, cercana a la unión costocondral.

Impresión diagnóstica:
Nódulo cavitado en lóbulo superior derecho, inespecífico. Fractura costal derecha anterior, no desplazada.